TC de tórax
Hallazgos: Examen con artefacto en movimiento lo que limita la interpretación de este. Árbol traqueo-bronquial principal permeable. Engrosamiento bronquial difuso de predominio en ambas bases pulmonares. Pulmones adecuadamente insuflados, sin imágenes de condensación ni nódulos mayores de 5 mm de diámetro. Opacidades de vidrio esmerilado y retículo subpleural en la zona declive y predominio de ambas zonas bases pulmonares. Atelectasias lineales bibasales. No se identifica derrame pleural. Pericardio sin alteraciones. Corazón de tamaño normal. Ateromatosis calcificada en arteria coronaria. Grandes vasos mediastínicos de calibre normales. Tronco de la arteria pulmonar de 24 mm. No se observan linfonodos mediastínicos aumentados de tamaño. Esqueleto torácico sin lesiones.
Impresión: Leves opacidad de vidrio esmerilado y retículo subpleural de predominio en ambas bases pulmonares que puede ser de origen inflamatorio infeccioso o enfermedad intersticial difusa. Leve engrosamiento bronquial difuso. Ateromatosis calcificada coronaria.